TOMOGRAFÍA COMPUTADA DE TÓRAX

HALLAZGOS:
Árbol tráqueo bronquial principal permeable. Densidades reticulares intralobulillares con bronquioloectasias por tracción en ambos lóbulos inferiores, con mayor extensión en el lóbulo inferior izquierdo. Imágenes similares se observan en el lóbulo medio. En el segmento apico posterior del lóbulo superior izquierdo se identifica una imagen quística de 13 mm de diámetro rodeada por un área de parénquima pulmonar con atenuación en vidrio esmerilado. Densidades lineales irregulares corticales en ambos lóbulos superiores. Las estructuras vasculares mediastínicas no presentan alteraciones. No se observa linfonodos mediastínicos aumentados de tamaño. Cámaras cardíacas de tamaño normal. Imagen de trombo en ramas segmentarias del lóbulo medio. Calcificaciones parietales aórticas. No se observa derrame pleural.

IMPRESIÓN:
Enfermedad pulmonar difusa con elementos de fibrosis, que puede corresponder a una UIP o NSIP fibrosa. Imagen quística en el lóbulo superior derecho rodeada por un área en vidrio esmerilado que puede corresponder a zona de hemorragia. Tromboembolismo pulmonar segmentario.